Tomografía computada de tórax

Descripción de hallazgos:
Vía aérea principal permeable. Focos de condensación en ambos lóbulos inferiroes Opacidades en vidrio esmerilado en todos los lóbulos, de distribución preferentemente peribroncovascular y periférica, y predominio en lóbulos inferiores. No se identifica nódulos sospechosos. No se observa derrame pleural ni pericárdico. Corazón levemente aumentado de tamaño. Grandes vasos mediastínicos de trayecto y calibre normales. El tronco de la arteria pulmonar mide aproximadamente 29 mm. No se observan linfonodos mayores de 10 mm. Esqueleto torácico sin lesiones traumáticas ni destructivas.

Impresión:
Neumonía multifocal bilateral que puede estar en el contexto de infección por germen atipico Cardiomegalia leve.